TC de tórax
Hallazgos: Via venosa subclavia izquierda, con extremo distal en vena cava superior. Árbol tráqueo-bronquial principal permeable. Grandes vasos mediastínicos de trayecto y calibre normal. Tronco de la arteria pulmonar mide 25 mm. La aorta ascendente mide 30 mm y la aorta descendente 23 mm Pulmones bien insuflados, sin imágenes de condensación. Nódulos pulmonares en el segmento superior y basal lateral del lóbulo inferior derecho, de 4 y 5 mm respectivamente, sin cambios. No han aparecido otros nódulos. No se observa derrame pleural ni neumotórax. No se observa linfonodos mediastínicos mayores a 10 mm. Corazón de tamaño normal.
Impresión diagnóstica: Nódulos pulmonares de naturaleza indeterminada, sin cambios al comparar con examen previo de diciembre del 2011.